Descripción de hallazgos:
Árbol traqueo-bronquial principal permeable. Pulmones adecuadamente insuflados, sin imágenes de condensación. Algunos nódulos centrolobulillares y algunos con morfología de árbol en brote en el segmento basal posterior del lóbulo inferior izquierdo. Tenues áreas en vidrio esmerilado en el lóbulo medio, inespecíficas. Leve enfisema paraseptal en la língula. Nódulo pulmonar sólido de 8 mm en el segmento superior del lóbulo inferior derecho (imagen 130). Nódulo pulmonar sólido de 6 mm en el segmento basal posterior del lóbulo inferior izquierdo (imagen 213). Superficies pleurales y pericardio sin alteraciones. Corazón de tamaño normal. Grandes vasos mediastínicos de trayecto y calibre normales. Placas de ateroma parcialmente calcificada en la aorta y vasos supraaórticos. No observo linfonodos mediastínicos aumentados de tamaño, sin embargo hay un cúmulo de linfonodos subcarinales de morfología conservada. Adenopatía hiliar derecha de 12 mm. Esqueleto torácico sin lesiones destructivas. Cambios degenerativos multisegmentarios de la columna dorsolumbar. Quiste simple renal derecho de 20 mm. Clips quirúrgicos en el lecho vesicular.

Impresión:
Nódulos pulmonares izquierdos centrolobulillares y algunos con morfología en árbol en brote, compatibles bronquiolitis infecciosa. Nódulos pulmonares sólidos bilaterales de mayor tamaño a derecha, se sugiere control con tomografía computada en seis meses. Leve enfisema paraseptal en la língula. Adenopatía hiliar derecha. Ateromatosis parcialmente calcificada aórtica y de vasos supraaórticos.